INFORME DE TC DE TÓRAX

DESCRIPCIÓN DE HALLAZGOS:
En la masa del lóbulo superior izquierdo ha aumentado de tamaño en su región superior. Previamente en esta región media 5,1 x 1 cm. y actualmente mide 6 x 2,3 cm. en los mismos diámetros. La región inferior cercana al hilio permanece sin variaciones significativas, al igual que la extensión al mediastino. La arteria pulmonar y bronquios adyacentes permanecen sin variaciones. Opacidades nodulares descritas en estudio previo a derecha sin variaciones. No se observa derrame pleural. Grandes vasos de trayecto normal. Arteria subclavia derecha aberrante como variante. Corazón de tamaño normal. Discreta cantidad de líquido pericárdico. Ascenso del hemidiafragma izquierdo sin variaciones.

IMPRESIÓN:
Aumento de tamaño de la masa del lóbulo superior izquierdo al comparar con estudio previo.